INFORME DE TC DE TÓRAX

HALLAZGOS:
Aorta torácica elongada, de calibre conservado en todos sus segmentos, con importante ateromatosis. No se identifican flaps de disección, dilataciones aneurismáticas ni segmentos estenóticos. Tronco de la arteria pulmonar de diámetro aumentado, mide 32 mm de diámetro. Corazón aumentado de tamaño a expensas de la aurícula izquierda. Adenopatía paratraqueal inferior izquierda y epipericárdica izquierda de 6 mm. Superficies pleurales y pericardio sin alteraciones. Árbol traqueo-bronquial principal permeable. Pulmones poco insuflados, sin imágenes de condensación. Bandas atelectásicas subpleurales en lóbulo medio y ambos lóbulos superiores. Nódulo de bordes bien definidos, de 7 mm en el segmento superior del lóbulo inferior izquierdo, con pequeñascalcificación central, de aspecto benigno. Engrosamiento septal bilateral liso, sugerente de edema pulmonar. Hernia hiatal por deslizamiento. Esqueleto torácico sin lesiones.

IMPRESIÓN:
Dilatación del tronco de la arteria pulmonar y cardiomegalia. Signos de edema pulmonar. Hernia hiatal.